TC de tórax

Antecedente clínico: CA de Ovario. Comparación con exámenes previos. Árbol traqueo-bronquial principal permeable. El nódulo sólido en el segmento apicoposterior del lóbulo superior izquierdo de 4 mm (imagen 28), y el nódulo sólido del segmento basal lateral del lóbulo inferior izquierdo de 4 mm (imagen171), no presentan cambios. Superficies pleurales y del pericardio sin alteraciones. Corazón tamaño normal. Leves calcificaciones en el plano valvular aórtico. Grandes vasos mediastínicos de calibre conservado. Escasas placas aórticas de ateroma calcificadas. Menor calibre de las venas yugular interna y braquiocefálica izquierdas, posiblemente por secuelas de trombosis. No se observa linfonodos mediastínicos mayores de 10 mm. Nódulo tiroideo izquierdo de 16 mm en su eje mayor sin cambios significativos. Reservorio de quimioterapia pectoral derecho, con catéter con extremo en vena cava superior y catéter central izquierdo sin reservorio con extremo distal también en vena cava superior.

Impresión:
Pequeños nódulos pulmonares que cumplen criterios de benignidad (estables desde el año 2010). Nódulo tiroideo izquierdo, estable en tamaño.